TC de tórax

Hallazgos:
Vía aérea principal permeable. No se identifica imágenes de condensación. Pequeño nódulo sólido calcificado de 4 mm en el segmento basal lateral del lóbulo inferior izquierdo, benigno. No se observa nódulos sospechosos. Bandas atelectásicas en lóbulos inferiores. No se identifica derrame pleural ni neumotórax. Corazón aumentado de tamaño a expensas de aurícula izquierda, prótesis valvular mitral. No se identifica derrame pericárdico. Grandes vasos mediastínicos de trayecto normal. Tronco de la arteria pulmonar aumentado de calibre, con dilatación de 35 mm de diámetro. Leve ateromatosis parcialmente calcificada de la aorta descendente. No se observa adenopatías mediastínicas. No se identifican lesiones óseas destructivas en el esqueleto torácico. Espondilosis y aumento de la cifosis dorsal fisiológica. Cambios postquirúrgicos de esternotomía en línea media con alambres metálicos continuos. Electrodos epicardicos.

Impresión:
Dilatación de la arteria pulmonar, sugerente de hipertensión pulmonar. Dilatación de aurícula izquierda. Ateromatosis aórtica.